TC de tórax
Hallazgos: Traquea y bronquios permeables, de calibre normal. No se observan focos de condensación ni nódulos mayores de 5 mm. Superficies pleurales normales, sin derrame. Aorta torácica y arteria pulmonar de calibre conservado. Corazón de tamaño normal. Linfonodos hiliares y mediastínicos de tamaño normal. Fractura de la cuarta, quinta y sexta costilla izquierda, no desplazadas, con signos de consolidación en evolución. No se observan colecciones superficiales.
Impresión: Fracturas costales izquierdas.